TOMOGRAFÍA COMPUTADA DE TÓRAX
HALLAZGOS: Ha desaparecido la colección de líquido y gas que ocupaba la región paratraqueal derecha. Se ha revertido la infiltración con líquido del tejido adiposo mediastínico, el cual actualmente es de volumen normal, con densidad tomográfica levemente heterogénea. También ha disminuido en forma significativa el engrosamiento del intersticio axial y periférico que comprometía el campo pulmonar derecho, y ha desaparecido casi por completo en las áreas de condensación que comprometían su lóbulo inferior. Se han hecho más evidentes múltiples linfonodos paratraqueales, subcarinales en la ventana aortopulmonar, si bien presenta un diámetro menor a 10 mm. Engrosamiento de densidad heterogenea que compromete el tejido extrapleural y aparentemente el plano de la pleura a derecha, de superficie mamelonada, hay presencia de una imagen biconvexa en el plano de la cisura mayor compatible con derrame loculado, de aproximadamente 3 cm y que no ha variado significativamente respecto a control previo. En el parénquima pulmonar se ha hecho evidente moderado enfisema de distribución centro lobulillar y secuelas retráctiles biapicales compatible esto último con secuela de radioterapia. Derrame pleural izquierdo de leve a moderada cuantía sin realce de hojas pleurales y que determina condensación pasiva atelectásica de segmento basal posterior. Aorta y la arteria pulmonar de calibre normal, permeables. Vena cava superior e inferior permeables. Corazón de tamaño normal. Vía venosa por vía subclavia izquierda con extremo distal a nivel de la vena cava superior.
IMPRESIÓN: Control evolutivo satisfactorio de mediastinitis destacando desaparición de colección paratraqueal y normalización de volumen y la densidad tomográfica del tejido adiposo mediastínico. Adenopatías mediastínicas. El engrosamiento de planos pleural y extrapleural derecho, puede estar dado por colecciones laminares de líquido y se sugiere controlar. Derrame pleural izquierdo moderado.